Informe de TC de tórax
Descripción de hallazgos: Tráquea y bronquios principales permeables. Foco de condensación y nódulos centrolobulillares en el segmento superior del lóbulo inferior izquierdo que se extiende hacia el segmento basal posterior. También se aprecian pequeños focos de relleno alveolar y opacidades centrolobulillares peribronquiales, algunas tipo árbol en brote, en los segmentos superior y basales medial y posterior del lóbulo inferior derecho y otros más en el segmento medial del lóbulo medio. Pequeño foco de condensación en la língula. Bandas atelectásicas en ambas bases pulmonares. Derrame pleural laminar bilateral. No se identifican adenopatías hiliares, mediastínicas ni axilares. Grandes vasos mediastínicos de calibre y trayecto conservado. Corazón de tamaño conservado, con menor densidad de las cavidades lo que puede traducir anemia. Tiroides aumentada de tamaño a expensas de lóbulo derecho. Catéter venoso central de inserción periférica, con extremo distal en vena cava superior. Esqueleto óseo torácico sin alteraciones traumáticas ni destructivas. En las imágenes visibles de abdomen se identifica esplenomegalia de hasta 13 cm.
Impresión: Pequeños foco de condensación y relleno alveolar bilaterales, de predominio en lóbulos inferiores sugerentes de proceso inflamatorio - infeccioso. Derrame pleural laminar bilateral. Esplenomegalia. Bocio.